Tomografía computada de tórax

Descripción de hallazgos:
Se obtiene contraste adecuado de la arteria pulmonar y sus ramas. No se observa defectos de llene sugerentes de trombos. El tronco de la arteria pulmonar se observa de calibre normal. Derrame pleural laminar a derecha y de moderada cuantía a izquierda. Condensación y disminución de volumen del lóbulo inferior izquierdo. La aorta se observa dilatada y elongada. La aorta ascendente alcanza 4,9 cm. En la aorta descendente proximal se observa una imagen sospecha de hematoma intramural de aproximadamente 7 a 8 mm. de espesor, que se extiende una longitud de aproximadamente 5 cm. Abundantes placas calcificadas en las paredes aórticas. Calcificaciones en arterias coronarias. Derrame pericárdico laminar.

Impresión:
Examen negativo para tromboembolismo pulmonar. Aneurisma de la aorta ascendente. Imagen sugerente de hematoma intramural en la aorta descendente proximal. Derrame pleural bilateral. Foco de condensación en lóbulo inferior izquierdo posiblemente por neumonia.